Tomografía computada de tórax
Descripción de hallazgos: Corazón y vasos mediastínicos de calibre conservado. Atelectasia pasiva de segmentos posteriores de ambos lóbulos inferiores. Mínimo enfisema pulmonar caracterizado por bulas aisladas. No se demostró adenopatías en mediastino. Calcificaciones de arterias coronarias, moderada. No observo foco de consolidación pulmonar parenquimatosa. En la estructura ósea no se demostró lesiones destructivas.
Impresión: Atelectasia pasiva, posiblemente hipo ventilatoria, parcial de lóbulos inferiores. Ateromatosis coronaria.